DESCRIPCIÓN DE HALLAZGOS: Árbol traqueo-bronquial principal permeable. No se observa imágenes de condensación ni nódulos pulmonares sospechosos. Superficies pleurales y pericardio sin alteraciones. Corazón de tamaño normal. Ateromatosis coronaria. Grandes vasos mediastínicos de calibre conservado. No se observa adenopatías mediastínicas, hiliares ni axilares. Esqueleto torácico sin lesiones de aspecto agresivo. Espondilosis dorsal leve.
IMPRESIÓN DIAGNÓSTICA: Sin evidencias de neumonía. Ateromatosis coronaria.